Informe de TC de tórax

Hallazgos:
Árbol traqueo-bronquial principal permeable. Discreto engrosamiento de las paredes bronquiales. Pulmones sin imágenes de condensación ni nódulos sospechosos. Bandas atelectásicas en el lóbulo medio. Dos pequeños nódulos sólidos de 2 mm en el segmento apical del lóbulo superior derecho (imagen 106) y de 4 mm en el lóbulo medio (imagen 144). Cambios fibróticos focales en el parénquima de la región medial del lóbulo inferior derecho, en relación con osteofitos marginales de la columna vertebral. Superficies pleurales y pericardio sin alteraciones. Corazón de tamaño normal. Grandes vasos mediastínicos de trayecto y calibre normales. Placas de ateroma parcialmente calcificadas aórticas.. No se observa linfonodos mediastínicos aumentados de tamaño. Cambios degenerativos de la columna dorsal. No se observa lesiones óseas destructivas.

Impresión diagnóstica:
Pequeños nódulos pulmonares derechos de naturaleza indeterminada. Ateromatosis aórtica.